Informe de TC de tórax
Descripción de hallazgos: Examen técnicamente adecuado, con buena opacificación de la arteria pulmonar y sus ramas. No se observan defectos de llene en el árbol arterial pulmonar compatibles con trombos. Tronco de la arteria pulmonar de 38 mm de diámetro, asociado a aumento de calibre de las arterias principales. Cámaras cardiacas de tamaño conservado, con relación VD/VI >1. Mínima cantidad de líquido pericárdico. Restantes vasos mediastínicos sin alteraciones. Pequeña placa parietal calcificada en arco aórtico. No se observan linfonodos mediastínicos aumentados de tamaño. Derrame pleural laminar derecho. Árbol traqueo-bronquial principal permeable. Engrosamiento del intersticio axial y periférico bilateral, con áreas parcheadas de vidrio esmerilado de predominio central. No se observa focos de condensación. Nódulo pulmonar sólido de 8 mm, de contornos lisos, en segmento apical del LSD (IMG 107). Cambios degenerativos multisegmentarios en columna dorsal.
Impresión diagnóstica: Examen sin evidencias de tromboembolismo pulmonar. Signos de edema pulmonar intersticial. Dilatación de la arteria pulmonar, sugerente de hipertensión pulmonar. Nódulo pulmonar derecho de naturaleza indeterminada.